TC de tórax

Hallazgos:
No se demostró adenopatías hiliares y mediastínicas, tampoco observo masas. El corazón y grandes vasos mediastino son de calibre y trayecto normales. Tráquea y bronquios principales permeables, leve cantidad de secreciones adosadas al lumen de la tráquea. Tenues opacidades en vidrio esmerilado centrolobulillares sugerente de compatible con bronquiolitis celular. No observo áreas de condensación ni nódulos pulmonares sospechosos. Superficies pleurales, pericardio sin alteraciones.

Impresión:
Sin evidencia de diseminación torácica. Signos de bronquiolitis respiratoria.